Hallazgos:
Tráquea y bronquios principales permeables. Estructuras vasculares de calibre normal. Ateromatosis aórtica y de vasos supraaórticos. Corazón aumentado de tamaño. Calcificaciones en arterias coronarias. Derrame pericárdico laminar. Aumento grosor de las paredes bronquiales en el lóbulo inferior izquierdo, con alguna bandas atelectásicas subsegmentarias y pequeño foco de condensación lobulillar. Ascenso de la cúpula frénica izquierda. 3 pequeños nódulos periférica con dos no mayores de 5 mm de diámetro en el lóbulo inferior derecho de aspecto inespecífico. Fenómenos degenerativos en columna dorsal.

Impresión:
Los hallazgos descritos en el lóbulo inferior izquierdo son compatibles con un cuadro inflamatorio infeccioso. Ateromatosis aórtica y coronaria. Pequeños nódulos inespecíficos en el lóbulo inferior derecho. Cardiomegalia y derrame pericárdico laminar.